TC de tórax
Descripción de hallazgos: Árbol traqueo-bronquial principal permeable. No se observa imagen de condensación ni nódulos sospechosos. Engrosamiento pleuro-pulmonar de los de ambos ápices pulmonares. Atelectasias subsegmentarias lineales en lóbulo superior derecho y lóbulo inferior izquierdo. No se identifica derrame pleural. Mínima cantidad de líquido pericárdico. Corazón de tamaño normal. Calcificaciones de la válvula mitral. Grandes vasos mediastínicos de trayecto y calibre normales. Ateromatosis aórtica y de vasos supraaórticos. No se observan linfonodos mediastínicos mayores de 10 mm. Lesión lítica asociado a engrosamiento trabecular del cuerpo vertebral de T9, compatible con hemangioma.
Impresión: Atelectasias subsegmentarias lineales bilaterales. Ateromatosis aórtica y de vasos supraaórticos.